Tomografía computada de tórax
Hallazgos: Corazón aumentado de tamaño especialmente a expensas de las aurículas y ventrículo derecho. Gruesas calcificaciones en el área de proyección de la válvula mitral. La aorta ascendente mide 32 mm. y la descendente 23 mm. Troncos supra aórticos normales. Calcificaciones parietales en el cayado aórtico. La arteria pulmonar principal mide 27 mm., la derecha 28 mm. y la izquierda 27 mm. Linfonodos mediastínicos de tamaño normal. En el parénquima pulmonar se observa aumento de densidad en vidrio esmerilado bilateralmente de distribución parcheada con engrosamiento de algunos septos interlobulillares y leve engrosamiento bronquial. Placas pleurales calcificadas bilaterales. Derrame pleural bilateral mayor a derecha. Dilatación de la vena cava inferior y venas hepáticas. Hepatomegalia.
Impresión: Cardiomegalia. Signo de congestión vascular pulmonar y de insuficiencia cardíaca derecha. Ateromatosis aórtica. Derrame pleural bilateral. Placas pleurales calcificadas compatibles con enfermedad pleural relacionada al asbesto.